TC de tórax
Descripción de hallazgos: Árbol traqueo-bronquial principal permeable. Engrosamiento bronquial difuso. Severo enfisema centrolobulillar y paraseptal difuso, asociado a bulas de predominio en lóbulos superiores de hasta 37 mm. No se observan nódulos sospechosos. Engrosamiento pleural apical bilateral. Pericardio sin alteraciones. Corazón de tamaño normal. Grandes vasos mediastínicos de trayecto y calibre normales. Placas ateromatosas calcificadas de la aorta torácica y abdominal. No se observan linfonodos mediastínicos aumentados de tamaño. Alteración difusa de la densidad ósea, con múltiples imágenes líticas de aspecto agresivo en arcos costales, cuerpos vertebrales, esternón, escápulas, clavículas y cabezas humerales, algunas con componente de partes blandas, la de mayor tamaño en el octavo arco costal posterior izquierdo, mide 54 mm. Se asocian a algunas fracturas costales en distintas etapas de consolidación.
Impresión diagnóstica: Compromiso óseo difuso según lo descrito, con masas de partes blandas, la mayor costal izquierda. Considerar mieloma múltiple entre los diagnósticos diferenciales. Severo enfisema pulmonar buloso. Ateromatosis aórtica y de vasos supra-aórticos.